Antecedentes clínicos:
CA de páncreas en tratamiento. Control.

Hallazgos:
Tráquea y bronquios permeables. Pequeñas imágenes nodulares pulmonares derechas menores de 4 mm, sin cambios en los controles. No han aparecido focos de condensación u otros nódulos. Superficies pleurales normales, sin derrame. Grandes vasos del mediastino y corazón sin cambios. No se observan linfonodos hiliares o mediastínicos aumentados de tamaño. No se observan adenopatías cervicales ni supraclaviculares. Estructura ósea sin lesiones.

Impresión diagnóstica:
Examen sin cambios al comparar con estudios anteriores. Pequeños nódulos sin variaciones.